TC de tórax
Hallazgos: Árbol traqueo-bronquial principal permeable. Pulmones sin imágenes de condensación ni nódulos sospechosos.Atelectasias subsegmentarias bibasales, mayores a izquierda. Leve derrame pleural bilateral, mayor a izquierda. Corazón de tamaño normal. Pericardio sin alteraciones. Grandes vasos mediastínicos de trayecto y calibre normales. Numerosas adenopatías mediastínicas que forman conglomerados y no presentan abscedación comprometiendo en forma bilateral los segmentos supraclaviculares, paratraqueales superiores e inferiores, hiliares e interlobares y además los segmentos retrotraqueales para-aórticos, sub-aórticos y subcarinales, en este último se aprecian las de mayor tamaño de hasta 18 mm en su eje menor. Además se aprecian adenopatías axilares y cervicales inferiores bilaterales de hasta 23 mm. También se observan adenopatías en la pared torácica y las cadenas mamarias. Esqueleto torácico sin lesiones destructivas.
Impresión: Numerosas adenopatías mediastínicas, hiliares y parietales bilaterales, que puede estar en contexto una enfermedad linfoproliferativa. Atelectasias subsegmentarias bibasales. Leve derrame pleural bilateral.